Tomografía computada de tórax

Hallazgos:
Vía aérea principal permeable. No se observa focos de condensación. Opacidades reticulares pulmonares bilaterales de distribución periférica y predominio basal, asociadas a engrosamiento septal, escaso vidrio esmerilado en los lóbulos inferiores, algunas bronquiolectasias por tracción y áreas de panalización. Opacidad nodular de 7 mm en el segmento apical de lóbulo superior derecho (imagen 42). No se observa derrame pleural. Superficie pleurales lisas. Grandes vasos mediastínicos de calibre conservado, con calcificaciones parietales aórticas. En particular, el tronco arterial pulmonar es de calibre normal. Corazón de tamaño normal. Linfonodos mediastínicos levemente aumentados de tamaño. Imágenes quísticas hepáticas, la mayor de 43 mm en el segmento VI. Moderada dilatación de la vía biliar intra y extrahepática hasta 16 mm en el colédoco, afinándose hacia distal. Esqueleto torácico sin lesiones destructivas.

Impresión:
Enfermedad pulmonar difusa con fibrosis, con patrón compatible con UIP. Nódulo pulmonar derecho de naturaleza indeterminada. Ateromatosis aórtica. Dilatación de la vía biliar.